Tomografía computada de tórax
Hallazgos: Reservorio de QMT con extremo distal en vena cava superior Árbol tráqueo-bronquial principal permeable. Grandes vasos mediastínicos de trayecto y calibre normal. Múltiples focos de condensación mal definidos, peribroncovascular, mayores a derecha. No se observan cavitaciones No se observa derrame pleural. Adenopatías mediastínicos, paratraqueales derechas, la mayor de ellas de 12 mm paratraqueal derecha. Corazón de tamaño normal.
Impresión: Múltiples focos de condensación que dado el contexto clínico son compatibles con neumonía multifocal. Adenopatías mediastínicas